DESCRIPCIÓN DE HALLAZGOS:
Tráquea y bronquios principales permeables, de calibre normal. Pulmones adecuadamente insuflados. En el segmento superior del lóbulo inferior derecho se identifican dos pequeños nódulos sólidos de 2 y 3 mm (Imágenes 156 y 160, respectivamente), que no han variado, pueden corresponder a cruces vasculares. No han aparecido otros nódulos. Sin condensación, derrame pleural ni neumotórax. No se observa linfonodos mediastínicos mayores de 10 mm. Corazón de tamaño normal. Sin derrame pericárdico. Grandes vasos mediastínicos de trayecto y calibre normal. Esqueleto torácico sin lesiones infiltrativas ni traumáticas evidentes. Cambios degenerativos de la columna dorsal. Reservorio de quimioterapia en región pectoral derecha con extremo distal en aurícula derecha. Tiroides aumentada de tamaño, de parénquima heterogéneo, con nódulo en el istmo, hiperdenso, de similar tamaño.

IMPRESIÓN:
Sin evidencia de diseminación torácica. Bocio y nódulo ístmico.